Tomografía computada de tórax
Descripción de hallazgos: Tráquea y bronquios principales permeables. Grandes vasos mediastínicos de trayecto y calibre normales, con placas de ateroma parcialmente calcificadas aórticas, varias hipodensas de superficie irregular en la aorta descendente. Pulmones sin imágenes de condensación. Algunos nódulos sólidos pulmonares bilaterales de distribución aleatoria de hasta 5 mm, aproximadamente 10. No se observa derrame pleural. No se observa linfonodos mediastínicos aumentados de tamaño. Corazón de tamaño normal. No se observa derrame pericárdico. Esqueleto torácico sin lesiones destructivas. Fracturas antiguas de 9º y 10º arcos costales posteriores derechos. Prótesis mamarias.
Impresión: Pequeños nódulos pulmonares bilaterales de naturaleza indeterminada. Ateromatosis aórtica, con placas de aspecto vulnerable en aorta descendente.